TOMOGRAFÍA COMPUTADA DE TÓRAX

HALLAZGOS:
Cánula traqueal aproximadamente a 58mm de la carina, con secreciones por sobre el balón. Imagen de condensación cavitada y de pared engrosada en segmento anterior del lóbulo superior derecho. Adyacente a esta lesión se observan otros pequeños focos nodulares, opacidades en vidrio esmerilado y dilatación de algunos bronquios que la marginan. Existen además otros focos de condensación de mayor tamaño en el segmento posterior del lóbulo superior derecho, en el segmento medial del lóbulo medio y en el aspecto posterior de ambos lóbulos inferiores. Algunos otros pequeños nódulos y opacidades en vidrio esmerilado bilaterales. Líquido pleural laminar bilateral. Grandes vasos mediastínicos sin cambios. Vías venosas yugulares bilaterales, la derecha con extremo distal en aurícula derecha y la izquierda en vena cava superior. Signos de hipertensión pulmonar, ya descritos en exámenes anteriores. Corazón con dilatación de las cámaras derechas, sin cambios. Adenopatías paratraqueales derechas e hiliares derechas de 10 mm. Resto del examen sin cambios significativos.

IMPRESIÓN:
Neumonía multifocal, con un foco de condensación cavitado en el lóbulo superior derecho. Considerar un origen embólico séptico.